Informe de TC de tórax
Hallazgos: Arbol traqueo bronquial permeable. Extenso derrame pleural derecho con condensación y atelectasia global del lóbulo inferior , lóbulo medio y parcial del lóbulo superior derecho Pulmón izquierdo sin alteraciones. No se observa adenopatías mediastínicas e hiliares. Camaras cardiacas de tamaño normal. No se observa derrame pericárdico. Calcificaciones parietales aórticas.
Impresión: Derrame pleural derecho con condensación y atelectasia pulmonar pasiva según lo descrito.